TC de tórax
Hallazgos: Vía aérea principal permeable. Engrosamiento leve de paredes bronquiales. Leve enfisema pulmonar paraseptal. Persisten los signos de fibrosis en el LID, caracterizados por bronquiectasias por tracción y panalización de predominio basal, con aumento de tamaño las aéreas quísticas. Mínimo retículo subpleural bilateral, con aisladas bronquiolectasias por tracción. Los focos de condensación del LID no han variado significativamente. El foco de vidrio esmerilado periférico en el segmento basal posterior del LII actualmente corresponde a una condensación que mide aproximadamente 64 mm (medía 35 mm). Los focos condensación nodulares peribroncovasculares en el lóbulo inferior izquierdo actualmente corresponden a un gran foco de 70 mm. Ha aparecido un nódulo de 10 mm en la língula. Engrosamiento pleural en el ápice derecho asociado a bronquiolectasias, sin cambios significativos. No se observa derrame pleural. Pericardio sin alteraciones. Corazón de tamaño normal. Ateromatosis aórtica y coronaria. Grandes vasos mediastínicos de trayecto y calibre normales. Adenopatías hiliares derechas y subcarinales de hasta 11 mm, sin varicaciones de tamaño respecto a estudio previo. Secuelas de fracturas costales bilaterales y espondilosis dorsal. No se observa lesiones óseas líticas.
Impresión diagnóstica: Foco de condensación en lóbulo inferior derecho, de similares características y aumento significativo de tamaño de los focos del lóbulo inferior izquierdo, hallazgos sugerentes de enfermedad neoplásica. Nódulo pulmonar en la língula, de naturaleza indeterminada. Signos de enfermedad intersticial con elementos de fibrosis, con mayor compromiso del lóbulo inferior derecho, sin variaciones significativas. Adenopatías hiliares derechas y subcarinales estables. Ateromatosis aórtica y coronaria. Mínimo enfisema pulmonar.